INFORME DE TC DE TÓRAX

ANTECEDENTES:
Tos y disnea.

DESCRIPCIÓN DE HALLAZGOS:
Tráquea y bronquios permeables. Leve engrosamiento bronquial bilateral. Bronquiectasias cilíndricas en los lóbulos inferiores, lóbulo medio y língula. Banda atelectásicas subsegmentarias basales bilaterales. Escasas imágenes de enfisema paraseptal. Superficies pleurales normales. Aorta torácica y arteria pulmonar de calibre conservado. Placas de calcio en la pared aórtica y el territorio coronario izquierdo. Corazón de tamaño normal. Linfonodos hiliares y mediastínicos normales. Esófago de grosor conservado. Estructura ósea sin lesiones.

IMPRESIÓN:
Bronquiectasias cilíndricas basales bilaterales. Aterosclerosis aórtica y coronaria.